Hallazgos: No se observan defectos de llene en el árbol arterial pulmonar compatibles con trombos. Tronco de la arteria pulmonar de 25 mm de diámetro. Cámaras cardiacas de tamaño conservado, con relación VD/VI < 1. Leve neumomediastino y enfisema subcutáneo en la región tóraco cervical bilateral. Grandes vasos mediastínicos de trayecto y calibre habituales. Ateromatosis mixta de la aorta y vasos supraaórticos. No se observan linfonodos mediastínicos aumentados de tamaño. Moderado derrame pleural bilateral. Atelectasias pasivas bibasales subsegmentarios. Árbol traqueo-bronquial principal permeable. Pulmones sin imágenes de condensación ni nódulos de aspecto sospechoso. Áreas de vidrio esmerilado difuso en el lóbulo superior derecho con tenue engrosamiento septal. Esqueleto torácico sin lesiones traumáticas evidentes. algunos cuerpos vertebrales presentan lesiones mixtas con contenido graso sugerentes de hemangiomas.
Impresión diagnóstica: Examen sin evidencias de tromboembolismo pulmonar. Áreas de vidrio esmerilado con engrosamiento septal en el lóbulo superior derecho, puede traducir congestión pulmonar, o cambios inflamatorios. Controlar. Discreto neumomediastino y enfisema subcutáneo tóraco cervical bilateral. Ateromatosis aórtica y de vasos supraaórticos.